Descripción de hallazgos: Árbol traqueobronquial principal permeable. Parénquima pulmonar sin imágenes de condensación. Han aparecido numerosos nódulos pulmonares sólidos bilaterales de distribución al azar y de contornos lobulados. El de mayor tamaño se localiza en el segmento superior del lóbulo inferior izquierdo y mide 16 mm (imagen 136). Los restantes nódulos pulmonares miden aproximadamente entre 4 y 13 mm (p.ej. imágenes 93, 106, 150, 169, 179, 191), identificando uno cavitado en el segmento posterior de lóbulo inferior izquierdo de 9 mm (imagen 252) Engrosamiento pleural focal de hasta 8 mm de espesor, subyacente al 4to arco costal anterior derecho, no identificando compromiso cortical evidente. No se observa derrame pleural. Corazón de tamaño normal. Pericardio sin alteraciones. Grandes vasos mediastínicos de trayecto y calibre normales. No se observa linfonodos mediastínicos aumentados de tamaño. Pequeñas imágenes cistoídeas en cuerpos vertebrales dorsales, que no han variado respecto estudio del 2013. Cambios postquirúrgicos conocidos en la región cervical izquierda. No se visualiza la vena yugular izquierdo.
Impresión: Numerosos nódulos pulmonares bilaterales compatibles con implantes secundarios de primario conocido. Engrosamiento pleural focal derecho de aspecto sospechoso.